Tomografía computada de tórax

Hallazgos:
Árbol traqueo-bronquial principal permeable. No se observa imágenes de condensación ni nódulos sospechosos. Nódulo subsólido de 4 mm en el segmento anterior de LSI. Otro de 3 mm de similares características en el segmento basal lateral del LID. Finas bandas atelectásicas del segmento medial del LM y língula. Superficies pleurales y pericardio sin alteraciones. Corazón de tamaño normal. Grandes vasos mediastínicos de trayecto y calibre normales. No se observan linfonodos mediastínicos aumentados de tamaño. Nódulo hipodenso tiroideo derecho, mide 9 mm. Leve espondilosis dorsal. No se observa lesiones óseas traumáticas ni infiltrativas evidentes.

Impresión diagnóstica:
Sin hallazgos sugerentes enfermedad hidatídica del tórax. Nódulo tiroideo derecho.